ANTECEDENTES: Descartar TEP. Cuenta con TAC de tórax del 19/11/2016.
HALLAZGOS: Examen técnicamente adecuado, con buena opacificación de la arteria pulmonar y sus ramas. No se observan defectos de llene en el árbol arterial pulmonar compatibles con trombos. El tronco de la arteria pulmonar mide 18 mm. Cámaras cardíacas de tamaño conservado, con relación VD - VI menor de 1. Grandes vasos mediastínicos sin alteraciones. No se observa linfonodos mediastínicos aumentados de tamaño. Superficies pleurales y pericardio sin alteraciones. Árbol traqueo-bronquial principal permeable. No se observan imágenes de condensación. Tres nódulos en el lóbulo superior derecho, el de mayor tamaño de 7 mm en el segmento apical y un nódulo de 5 mm en el segmento superior del lóbulo inferior derecho, sin cambios respecto a estudio previo. Cambios cicatriciales en el segmento posterior del LSD con enfisema paracicatricial asociado. Esqueleto torácico sin lesiones traumáticas ni infiltrativas evidentes. Pequeña hernia diafragmática posterior derecha, con contenido adiposo.
IMPRESIÓN: Examen sin evidencias de tromboembolismo pulmonar. Pequeños nódulos pulmonares derechos, de naturaleza indeterminada. Leves cambios cicatriciales en el LSD.